Informe de TC de tórax
Descripción de hallazgos: Vía aérea central permeable. Parénquima pulmonar de volumen y arquitectura conservados, presentando nódulo del lóbulo inferior derecho de 5 mm (imagen 194). El nódulo descrito no ha variado, y no observo nuevos nódulos sospechosos. Trazas de enfisema, sin cambios. Opacidades centrolobulillares agrupadas en lóbulo inferior izquierdo, no evidente en estudio previo y que posiblemente refleja bronquiolitis (imagen 277). Corazón y grandes vasos de calibre y trayecto normal, no se demostró linfoadenopatías mediastínicas. Reservorio en la pared torácica superior derecha, con extremo del catéter en vena cava superior.
Impresión: Nódulo pulmonar, que permanece estable. Foco de bronquiolitis del lóbulo inferior izquierdo.